HALLAZGOS:
Árbol traqueo-bronquial principal permeable. Extenso compromiso pulmonar bilateral tanto periférico como peribroncovascular, de predominio basal y periférico. Pequeño foco de condensación peribroncovascular en el segmento anterior del lóbulo superior derecho. No se identifican nódulos sospechosos. Superficies pleurales y pericardio sin alteraciones. Corazón de tamaño normal. Grandes vasos mediastínicos de trayecto y calibre normales. Ateromatosis aórtica y de vasos supraaórticos. Adenopatías subcarinales y paraaórticas de hasta 10 mm. Esqueleto torácico sin lesiones de aspecto agresivo. En los segmentos visibles del abdomen se identifica un granuloma hepático calcificado.

IMPRESIÓN:
Neumopatía multifocal con patrón altamente sugerente de COVID 19. Adenopatías mediastínicas inespecíficas. Ateromatosis aórtica y de vasos supraaórticos.